TC de tórax
Hallazgos: Vía aérea principal permeable. Leve engrosamiento bronquial. Enfisema paraseptal sustancial y centroacinar confluente, de predominio superior, que determina distorsión de la arquitectura pulmonar. Opacidades reticulares bilaterales, sin caracteres ni distribución específica, asociando hacia la base derecha escaso vidrio esmerilado. Leve dilatación bronquial y algunas bronquiolectasias por tracción, más acentuadas en regiones apicales, en lóbulo medio y base pulmonar derecha. No se observa panalización. No se identifican focos de condensación ni nódulos sospechosos. Bandas pleuroparenquimatosas bilaterales, de predominio apical. No se observa derrame pleural ni pericárdico. Corazón de tamaño normal. Calcificaciones en vasos coronarios. Aorta descendente de calibre limite normal, mide 30 mm. Resto de los grandes vasos mediastínicos de calibre normal. Placas ateromatosas calcificadas aórticas y en vasos supraaórticos. No se observan adenopatías mediastínicas. Esqueleto torácico sin lesiones agresivas. Fractura antigua del aspecto anterolateral del cuarto y quinto arco costal izquierdo. Esteatosis hepática y sobredistensión vesicular.
Impresión: Extenso enfisema pulmonar. Leve compromiso intersticial pulmonar, de extensión limitada y sin elementos de especificidad. Ateromatosis aortocoronaria y de vasos supraaórticos.